Informe de TC de tórax
Hallazgos: Se compara con examen previo del 15.09.2019. Tubo traqueal normosituado. Secreciones mucosas endobronquiales difusas, especialmente en relación al bronquio del segmento posterior del lóbulo superior derecho y otro tapón que obstruyen totalmente el bronquio del lóbulo inferior derecho, determinando atelectasia total del mismo y escaso derrame pleural. Banda atelectásica en segmento basal posterior del lóbulo inferior izquierdo. Han disminuido los signos de bronquiolitis infecciosa en el LII. Enfisema centrolobulillar moderado. Pericardio sin alteraciones. Corazón de tamaño normal. Grandes vasos mediastínicos de calibre y trayecto conservado. Catéter venoso central yugular izquierdo con extremo distal en vena cava superior. No se observan adenopatías mediastínicas. Esqueleto torácico sin lesiones traumáticas infiltrativas evidentes. Sonda de nutrición enteral en esófago con extremo distal del estómago.
Impresión: Abundantes secreciones mucosas endobronquiales, que determinan obstrucción total del lóbulo inferior derecho, con atelectasia total secundaria. Banda atelectásica en el lóbulo inferior izquierdo. Enfisema pulmonar moderado.